Tomografía computada de tórax
Hallazgos: Tráquea y bronquios permeables. No se observa neumotórax. El derrame pleural izquierdo ha aumentado al comparar con examen anterior, actualmente es moderado, tiene baja densidad. Atelectasia del lóbulo inferior izquierdo y parte del lóbulo superior izquierdo. En el hemitórax derecho se observan algunas bandas lineales de aspecto atelectásico. Grandes vasos y corazón sin cambios. No se observa derrame pericárdico. Fracturas costales múltiples y fractura esternal.
Impresión: Aumento del derrame pleural izquierdo al comparar con estudio anterior. Condensación atelectásica en el lóbulo inferior izquierdo y língula. Fracturas costales múltiples y esternal.